TC de tórax

Hallazgos:
Árbol tráqueo-bronquial principal permeable. Tubo endotraqueal ubicado a 53 mm de la carina. Engrosamiento bronquial difuso. Cambios postquirúrgicos del lóbulo superior derecho, con elementos metálicos subpleurales apicales. No se observa imágenes de condensación ni nódulos sospechosos. Nódulos centrilobulillares en los segmentos basales de los lóbulos inferiores, y, en menor medida, en segmento lateral del lóbulo medio y língula, con algunas imágenes de árbol en brote y algunas áreas de vidrio esmerilado peribroncovasculares derechas. Moderado enfisema centrilobulillar y paraseptal sustancial. Leve derrame pleural bilateral, con atelectasias de los segmentos basales posteriores y laterales de los lóbulos inferiores. Leve derrame pericárdico. Grandes vasos mediastínicos de trayecto y calibre normal. Placas ateromatosas calcificadas aorto-coronarias. Corazón de tamaño normal. Adenopatías paratraqueal inferior derecha y subcarinal de 10 mm. Catéter venoso central derecho con extremo distal en la unión cavo atrial. Sonda enteral con su extremo en la cámara gástrica.

Impresión:
Signos de bronquiolitis infecciosa bilateral. Leve derrame pleural bilateral. Moderado enfisema pulmonar. Ateromatosis aortocoronaria.